Tomografía computada de tórax
Hallazgos: Examen técnicamente adecuado, con buena opacificación de la arteria pulmonar y sus ramas. No se observan defectos de llene en el árbol arterial pulmonar compatibles con trombos. Tronco de la arteria pulmonar de 32 mm de diámetro. Cámaras cardiacas de tamaño conservado, con relación VD/VI < 1. No se observa derrame pericárdico. Grandes vasos mediastínicos de calibre normal. Ateromatosis calcificada aórtica y de vasos supraaórticos. Adenopatías hiliares, paratraqueales inferiores bilaterales y subcarinales de hasta 16 mm de diámetro menor. Leve a moderado derrame pleural bilateral, mayor a izquierda. Vía aérea principal permeable. Leve engrosamiento bronquial difuso bilateral. Persisten las opacidades reticulares de predominio basal y periférico, de leve mayor magnitud con respecto a estudio previo. Tenue patrón en mosaico en ambas bases pulmonares. Han aparecido opacidades en vidrio esmerilado bilaterales, mal definidas, en ambos lóbulos superiores, en el segmento lateral de la língula y en el segmento superior del lóbulo inferior izquierdo, de predominio peribroncovascular. Nódulos pulmonares bilaterales menores de 5 mm, algunos de estos calcificados, sin variaciones significativas. No se identifican lesiones óseas de aspecto agresivo en el esqueleto torácico.
Impresión: Examen sin evidencias de tromboembolismo pulmonar. Dilatación del tronco de la arteria pulmonar. Ateromatosis aórtica y de ramas supraaórticas. Opacidades en vidrio esmerilado bilaterales mal definidas, de predominio peribroncovascular, asociadas a leve engrosamiento bronquial difuso y leve-moderado derrame pleural bilateral. Estos hallazgos podrían estar en contexto inflamatorio - infeccioso. Enfermedad pulmonar intersticial sin elementos de especificidad, de leve mayor magnitud con respecto estudio previo. Nódulos pulmonares bilaterales, de naturaleza indeterminada, sin variaciones significativas.